HALLAZGOS:
Examen técnicamente adecuado, con buena opacificación de la arteria pulmonar y sus ramas. No se observan defectos de llene en el árbol arterial pulmonar compatibles con trombos. Tronco de la arteria pulmonar de 21 mm de diámetro. Cámaras cardiacas de tamaño conservado, con relación VD/VI < 1. Grandes vasos mediastínicos sin alteraciones. Ateromatosis cálcica en vasos supraorticos Linfonodo paratraqueal superior e inferior derecho aumentados de tamaño, mide 10.2 mm de eje menor.. Superficies pleurales y pericardio sin alteraciones. Árbol traqueo-bronquial principal permeable. Pulmones adecuadamente insuflados, con un patrón en vidrio esmerilado No se observan focos de condensacion ni nódulos >4 mm Esqueleto torácico sin lesiones tramáticas ni infiltrativas evidentes.

IMPRESIÓN:
Examen sin evidencias de tromboembolismo pulmonar. Aumento de la densidad en forma difusa de parénquima pulmonar que entro de sus diagnósticos diferenciales se encuentran una neumonía intersticial aguda, una hemorragia alveolar difusa, congestión pulmonar, siendo menos probable su origen infeccioso. Ateromatosis de vasos supraorticos.